INFORME DE TC DE TÓRAX
HALLAZGOS: Árbol tráqueo-bronquial principal permeable. En segmento posterior del lóbulo superior derecho persiste masa de contornos espiculados y con cavitaciones centrales, de mayor tamaño que estudio previo, actualmente mide 59 x 42 mm de diámetros mayores, con amplio contacto con la superficie pleural , y mayor compromiso de la pared costal adyacente con lesiones lìticas en el arco posterior de la tercera costilla y cuerpo de la escápula. Masa paravertebral de 16 mm, compromete cortical lateral derecha de cuerpo D4. Enfisema paraseptal y centroacinar severo. No se observa derrame pleural. Linfonodo subcarinal aumentado de tamaño (14 mm) con centro hipodenso sin cambios. Linfonodos hiliares aumentados de tamaño (9 mm). sin variaciones. Corazón de tamaño normal. Grandes vasos mediastínicos de trayecto y calibre normal. Calcificaciones parietales en arco aortico. Gran hernia hiatal que contiene a todo el estomago.
IMPRESIÓN: Control de Neoplasia pulmonar del lóbulo superior derecho, de mayor tamaño respecto a control previo. Hay mayor compromiso de la pared costal y se ha hecho evidente una masa paravertebral con incipiente compromiso oseo vertebral. Extenso enfisema pulmonar. Gran hernia hiatal por deslizamiento.